Tomografía computada de tórax

Antecedentes:
Síndrome consuntivo. Observación síndrome paraneoplásico.

Hallazgos:
Árbol traqueobronquial principal permeable. Pulmones poco insuflados, sin focos de condensación ni nódulos mayores de 6 mm. Pequeñas opacidades nodulares en el aspecto posterior del lóbulo superior derecho, inespecíficos. Corazón de tamaño conservado. Calcificaciones coronarias. Pericardio fino, sin derrame. Superficies pleurales sin alteraciones. Grandes vasos mediastínicos permeables y de calibre normal. Aorta torácica de calibre normal, con leve a moderada ateromatosis mixta, algo mayor en el arco y aorta descendente. Placas ateromatosas en troncos supraaórticos. Linfonodos mediastínicos menores de 10 mm. Adenopatía axilar izquierda de 11 mm, inespecífica. Aumento de atenuación del celular subcutáneo de la pared toracoabdominal, de posible origen congestivo. Esqueleto torácico sin lesiones agresivas evidentes. Fractura y aplastamiento de la plataforma superior de T12 y L1. Secuela de fractura del cuerpo del esternón.

Impresión:
Opacidades nodulares en lóbulo superior derecho, inespecíficas. Pueden ser de origen inflamatorio. Ateromatosis aórtica y coronaria y de vasos supraaórticos. Adenopatía axilar izquierda, inespecífica. Algunos signos de edema de la pared toracoabdominal.